Tomografía computada de tórax

Antecedentes clínicos:
Tumor periampular. Etapificación.

Descripción de hallazgos:
Vía aérea permeable. No se observan focos de condensación ni nódulos sospechosos. Atelectasias lineales basales bilaterales. Leve derrame pleural bilateral y atelectasia pasiva adyacente. Aorta de trayecto y calibre conservado. Placa de calcio aislada en el territorio coronario izquierdo. Arteria pulmonar de calibre conservado. Corazón aumentado de tamaño a expensas de la aurícula izquierda. Leve derrame pericárdico. Linfonodos mediastínicos e hiliares de tamaño normal. Esófago de grosor conservado. Estructura ósea sin lesiones destructivas o infiltrativas.

Impresión:
Examen sin hallazgos sugerentes diseminación torácica. Leve derrame pleural. Leve derrame pericárdico. Cardiomegalia.